Descripción de hallazgos: Árbol traqueo-bronquial principal permeable. Pulmones adecuadamente insuflados, sin imágenes de condensación. Atelectasias subsegmentarias en lóbulo medio y lóbulos inferiores. Opacidades nodulares pulmonares: · Poligonal aplanado de 3 mm en el segmento apical del LSD, benigna. · Subpleural poligonal de 4 mm en el segmento medial del lóbulo medio, benigna. · De 4 mm en el segmento superior del LII. · Subpleural de 5 mm en el segmento basal posterior del LII. Leve derrame pleural izquierdo. No se observa derrame pleural a derecha. Corazón de tamaño normal. Pericardio sin alteraciones. Grandes vasos mediastínicos de trayecto y calibre normales. Adenopatía paraesofágica de 11 mm. Adenopatía en la cadena mamaria izquierda de 7 mm. Adenopatía paracardíaca de 9 mm Esqueleto torácico sin lesiones.
Impresión: Leve derrame pleural izquierdo. Opacidades nodulares pulmonares, de aspecto benigno. Adenopatía mamaria izquierda, paracardiaca y periesofágica.